Descripción de hallazgos: Examen técnicamente adecuado, con buena opacificación de la arteria pulmonar y sus ramas. Se observan defectos de llene endovasculares compatibles con trombos en todas las ramas arteriales segmentarias de ambos pulmones. Tronco de la arteria pulmonar de 31 mm de diámetro. Relación VD/VI mayor a 1, con dilatación de las cavidades cardiacas derechas y reflujo de medio de contraste hacia la vena cava inferior y las venas suprahepáticas. Leve ateromatosis cálcica aórtica. No se observan linfonodos mediastínicos aumentados de tamaño. Leve derrame pleural bilateral. No se observa derrame pericárdico. Árbol traqueo-bronquial principal permeable. Pequeño foco de condensación de forma triangular y base pleural, en el segmento lateral del lóbulo medio, que puede corresponder a infarto o hemorragia pulmonar. Esqueleto torácico sin alteraciones significativas.
Impresión: Tromboembolismo pulmonar multisegmentario bilateral, con signos de sobrecarga ventricular derecha. Pequeño foco de condensación de base pleural en el segmento lateral del lóbulo medio, que puede corresponder a infarto o hemorragia pulmonar. Leve derrame pleural bilateral.